Tomografía computada de tórax

Hallazgos:
Adecuada opacificación de la arteria pulmonar y sus ramas. No se observan defectos de llene en el árbol arterial pulmonar compatibles con trombos. Tronco de la arteria pulmonar de 27 mm de diámetro. Arterias bronquiales de calibre normal. Cámaras cardiacas de tamaño conservado, con relación VD/VI < 1. Grandes vasos mediastínicos sin alteraciones. Ateromatosis calcificada aórtica y de vasos coronarios. No se observan linfonodos mediastínicos aumentados de tamaño. Moderado derrame pleural bilateral y atelectasias pasivas de ambos lóbulos inferiores. Árbol traqueo-bronquial principal permeable. Múltiples opacidades parcheadas bilaterales con atenuación en vidrio esmerilado, parcialmente definidas. Engrosamiento septal liso, predominantemente en ambos ápices pulmonares. No identifican nódulos mayores de 5 mm. Esqueleto torácico sin lesiones traumáticas ni infiltrativas evidentes.

Impresión:
Examen sin evidencias de tromboembolismo pulmonar. Ateromatosis calcificada aórtica y de vasos coronarios. Opacidades parenquimatosas en vidrio esmerilado y engrosamiento septal liso, hallazgos sugerentes de moderada congestión pulmonar. Derrame plural bilateral